HALLAZGOS:
Arbol traqueo-bronquial principal permeable. Múltiples nódulos pulmonares sólidos, la gran mayoría estables respecto al examen previo, un nodulo del LSD ha disminuido levemente de 9 a 7 mm (img 46). Corazón de tamaño normal. No se observa derrame pericárdico. Múltiples adenopatías paratraqueales superior, inferior y subcarinales, aortopulmonares, paraaórticos y en ambos hilios pulmonares, conformando conglomerados los cuales no han cambiado en número ni tamaño respecto al examen previo, determinan desplazamiento y estenosis de la vena cava superior y vena pulmonar superior derecha. Tras la inyeccion de contraste estas realzan moderadamente, con patron heterogeneo pero sin evidente necrosis central. Hay finas estructuras vasculares intranodales visibles. Esqueleto torácico muestra multiples lesiones óseas escleroticas dorsales y costales. Lesiones focales hepáticas y esplénicas sin cambios respecto a examen previo.

IMPRESIÓN:
Enfermedad neoplasica diseminada, con lesiones pulmonares, nodales, oseas y hepatoesplenicas, sin variaciones significativas desde ultimo control de año 2013, entre otras posibilidades diagnosticas plantea un proceso linfoproliferativo de bajo grado.